Informe de TC de tórax

Hallazgos:
Masa cervical izquierda heterogénea de ubicación lateral al lóbulo tiroideo izquierdo y tráquea, determinando desplazamiento de las estructuras del paquete vásculo-nervioso, de la tráquea, glándula tiroides y esófago cervical. Mide aproximadamente 48 mm en su eje axial mayor. Tráquea torácicay bronquios principales permeables. No se identifican imágenes de condensación. Pequeño nódulo de 4 mm en el segmento apicoposterior del lóbulo superior izquierdo (imagen 127) Pequeñas opacidades nodulares de hasta 4 mm adosadas a la cisura menor en el segmento superior del lóbulo inferior derecho, que pueden corresponder a linfonodos. Atelectasia parcial del segmento medial del lóbulo medio. Grandes vasos mediastínicos de calibre conservado. No se observa derrame pleural . Pericardio sin alteraciones. Corazón de tamaño normal. No identifico linfonodos mediastínicos ni hiliares mayores de 10 mm. No se observan adenopatías axilares. Pequeño defecto diafragmático con el aspecto posteromedial basal izquierdo, con ascenso de contenido adiposo en situación paravertebral izquierda aproximadamente hasta el nivel de T9, que mide 35 x 35 mm en sus diámetros axiales principales y 97 mm en su eje cefalocaudal. Esqueleto torácico sin lesiones de aspecto infiltrativo ni destructivo evidentes.

Impresión diagnóstica:
Masa cervical izquierda de aspecto neoplásico. Pequeño nódulo sólido en lóbulo superior izquierdo, de naturaleza indeterminada. Hernia diafragmática paravertebral izquierda con contenido adiposo.